INFORME DE TC DE TÓRAX

HALLAZGOS:
Tráquea y bronquios principales permeables. Parénquima pulmonar de volumen normal, se identifica foco periférico de consolidación en el segmento medial del lóbulo medio, con broncograma aéreo que retrae levemente la interfase pleural adyacente, además de múltiples opacidades centro lobulillares en vidrio esmerilado y engrosamiento de los septos interlobulillares y peribronco vascular lo que es más evidente hacia las bases. En el lóbulo inferior izquierdo hay un nódulo mal delimitado, que mide aproximadamente 15 mm. No hay lesiones pulmonares cavitadas ni tampoco en árbol en brote. En el mediastino se visualiza remanente tímico de tamaño esperable para la edad, sin evidenciarse adenopatías ni masas. Aorta y arteria pulmonar de calibre normal. Corazón de tamaño conservado. Derrame pericárdico laminar. Mínimo derrame pleural.

IMPRESIÓN:
Focos de consolidación en lóbulo medio y lóbulo inferior izquierdo que podrían corresponde a foco neumónico si bien no se puede descartar otra etiología, se sugiere controlar. Signos de edema pulmonar intersticial. Mínimo derrame pleural y pericárdico.